Hallazgos: Árbol tráqueo-bronquial principal permeable. Áreas de enfisema paraseptal y centro-lobulillar leve. Bronquiectasias en el segmento apicoposterior del LSD y bronquiectasias quísticas en el LII, mayores en el segmento superior que generan retracción del parénquima adyacente. En la base del LII se observan signos de obstrucción bronquial crónica. Bandas parenquimatosas densas asociado a fenómeno de retracción del parénquima adyacente en ambos ápices pulmonares. Atelectasia cicatricial subsegmentaria de la língula. Nódulo pleural pulmonar derecho, de 5 mm (imagen 267), sin cambios respecto de examen previo. Pequeños engrosamientos pleurales de aspecto cicatricial. Desviación del mediastino a izquierda. Corazón de tamaño normal. Pericardio sin alteraciones. Grandes vasos mediastínicos de trayecto y calibre normales. No se observa linfonodos mediastínicos aumentados de tamaño. Esqueleto torácico sin lesiones traumáticas ni infiltrativas.
Impresión: Cambios cicatriciales bilaterales. Bronquiectasias en el pulmón izquierdo, mayores en el lóbulo inferior. Enfisema pulmonar. Pequeño nódulo pulmonar subpleural basal derecho, inespecífico. Enfisema pulmonar.